TC DE TÓRAX
HALLAZGOS: Examen limitado por artefactos de movimiento. Árbol traqueo-bronquial principal permeable. Pulmones parcialmente insuflados. Se observa opacidad en vidrio esmerilado en la porción declive de ambos campos pulmonares, posiblemente debido a hipoinsuflacion. Parénquima pulmonar parcialmente evaluable debido a artefacto de movimiento, en estas condiciones no se observan condensaciones ni nódulos mayores a 4 mm. Enfisema centrolobulillar y escaso paraseptal, de predominio hacia los lóbulos superiores. Superficies pleurales y pericardio sin alteraciones. Corazón de tamaño normal. Grandes vasos mediastínicos de trayecto y calibre normales. Placas ateromatosas parietales calcicas en el arco aortico. No se observan linfonodos mediastínicos aumentados de tamaño. Esqueleto torácico sin lesiones. Incidentalmente se observa pequeño nódulo tirodeo derecho hipodenso, de 4 mm. Hígado de forma normal, presenta bordes romos y disminución de la densidad tomográfica. Algunas áreas de menor realce parenquimatoso, inespecíficas. Leve cantidad de líquido libre perihepatico.
IMPRESIÓN: Enfisema centrolobulillar y escaso paraseptal. Ateromatosis parietal calcica del arco aortico. Pequeño nódulo tirodeo derecho. Se sugiere evaluar en forma dirigida. Leve ascitis. Signos de daño hepático crónico